TC DE TÓRAX

DESCRIPCIÓN DE HALLAZGOS:
Árbol tráqueo-bronquial principal permeable. No se observan imágenes de condensación. Múltiples nódulos pulmonares sólidos bilaterales, el mayor de 10 mm en el segmento basal anterior del lóbulo inferior derecho. Engrosamiento pleural nodular del lóbulo inferior izquierdo, con un nódulo de aproximadamente 28 x 25 mm en la pleura diafragmática anterior, un foco nodular alargado de centro hipodenso de aproximadamente 42 x 29 mm en relación a segmento basal lateral y otras áreas nodulares más pequeñas. Mínimo derrame pleural izquierdo. Aorta torácica elongada y dilatada, con placas de ateroma calcificadas parietales, destacando aumento de diámetro de la porción ascendente hasta 43 mm. Corazón de tamaño normal. Calcificaciones en arterias coronarias. No se observan linfonodos mediastínicos aumentados de tamaño. Nódulo sólido mamario derecho de 12mm. Pequeña hernia hiatal por deslizamiento. Dispositivo marcapasos en pared torácica anterior izquierda con electrodos en aurícula y ventrículo derechos.

IMPRESIÓN:
Múltiples nódulos pulmonares bilaterales sugerentes de implantes secundarios. Engrosamiento pleural nodular y mínimo derrame pleural a izquierda de aspecto neoplásico, posiblemente corresponda a compromiso secundario. Dilatación de aorta torácica, con mayor compromiso de aorta ascendente. Ateromatosis cálcica aórtica y coronaria. Nódulo sólido mamario derecho.